Tomografía computada de tórax
Descripción de hallazgos: Tráquea y bronquios fuentes permeables. Discreto engrosamiento de las paredes bronquiales del lóbulo superior derecho. No se observa focos de condensación ni nódulos pulmonares sospechosos. El lóbulo superior derecho se encuentra disminuido de volumen, presenta algunas bandas parenquimatosas, impactaciones mucosas y densidades centrolobulillares, especialmente en los segmentos apical y posterior, la mayoría calcificadas. No se observa derrame pleural ni neumotórax. Grandes vasos del mediastino de calibre normal. Corazón de tamaño normal. No se observa adenopatías mediastínicas ni axilares. Esqueleto torácico sin lesiones destructivas ni traumáticas. Leve alteración de la densidad ósea, posiblemente en contexto de enfermedad de base.
Impresión diagnóstica: Atelectasia parcial y signos de enfermedad crónica de la vía aérea pequeña del lóbulo superior derecho.